Hallazgos: Vía aérea principal permeable. Disminución significativa de los focos parcheados de vidrio esmerilado bilaterales, persistiendo un foco en el segmento basal lateral del lóbulo inferior derecho y otros en el segmento basal posterior contralateral. No se observa focos de condensación. Nódulo subpleural calcificado del segmento apicoposterior del lóbulo superior izquierdo, benigno. No se observa nódulos sospechosos. Superficies pleurales y pericardio sin alteraciones. Corazón de tamaño normal. Grandes vasos mediastínicos de trayecto y calibre conservado. No se observa linfonodos mediastínicos aumentados de tamaño. Esqueleto torácico sin lesiones traumáticas ni infiltrativas evidentes.
Impresión: Resolución casi completa de los focos de vidrio esmerilado bilaterales.